Tomografía computada de tórax
Hallazgos: Tubo traqueal posición baja, insinuado al bronquiofuente derecho. Engrosamiento bronquial bilateral. Secreciones traqueo bronquiales derechas y a la altura de la carina. No se observan focos de condensación ni nódulos sospechosos. No se observa derrame pleural. Grandes vasos mediastínicos de trayecto y calibre conservados. Corazón de tamaño normal. Discreta cantidad de líquido pericárdico. Linfonodos hiliares y mediastínicos normales. No se observa lesiones óseas destructivas.
Impresión: Tubo traqueal en posición baja, insinuado en bronquio fuente derecho. Engrosamiento bronquial bilateral que puede corresponder a cambios inflamatorios.